TC de tórax
Hallazgos: La raíz aórtica mide 2.7 cm a nivel del anillo, 3.4 cm a nivel sinusal y 2,9 cm en la unión sino tubular. El diámetro máximo de la aorta ascendente alcanza 3.7 cm lo que está dentro de rangos normales. A nivel del arco aórtico y aorta descendente se observa abundantes placas calcificadas. En aorta ascendente se observa una placa calcificada adyacente a la emergencia del tronco arterial braquiocefálico derecho. Aorta ascendente y descendente elongadas. El árbol traqueo bronquial principal se observa permeable. No se observa linfonodos mediastínicos aumentados de tamaño. El tronco de la arteria pulmonar y sus ramas se observan de calibre normal. Cámaras cardíacas de tamaño normal. Abundantes calcificaciones en las arterias coronarias. Pequeña hernia diafragmática derecha posterior con contenido adiposo. Lesión quistica de 2 cm de diámetro en la cola del páncreas y otra de 1 cm a nivel del cuerpo
Impresión: Ateromatosis cálcica aórtica y coronaria. No se observa evidencias de aneurisma aórtico. Lesiones quísticas pancreáticas. Se sugiere complementar el estudio con RM.